Tomografía computada de tórax

Descripción de hallazgos:
Se compara con TAC previo del 2.12.2009. El derrame pleural izquierdo ha disminuido en forma significativa. El lóbulo inferior izquierdo se ha reexpandido. Persisten algunas imágenes lineales con aspecto de bandas atelectásicas en este lóbulo. También se observa algunas bandas atelectásicas en língula y lóbulo medio. El árbol tráqueo bronquial principal se observa permeable. No identifico nódulos pulmonares. Las estructuras vasculares mediastínicas no presentan alteraciones. No se observa linfonodos mediastínicos aumentados de tamaño. Cámaras cardíacas de tamaño normal.